Tomografía computada de tórax
Hallazgos: Árbol traqueo-bronquial principal permeable. No se observa imágenes de condensación. Nódulo peribronquiolar del segmento basal lateral del lóbulo inferior derecho, sin cambios (imagen 194). No han aparecido nódulos sospechosos. Superficies pleurales y pericardio sin alteraciones. Corazón de tamaño normal. Grandes vasos mediastínicos de trayecto y calibre normales. No se observa linfonodos mediastínicos aumentados de tamaño. Lesiones escleróticas de aspecto no agresivo en el cuarto y noveno arcos costales izquierdos, sin cambios. Cambios degenerativos de la columna dorsal. Reservorio de quimioterapia en región pectoral derecha, con extremo distal de catéter en vena cava superior.
Impresión: Examen sin evidencia de diseminación torácica.